Tomografía computada de tórax
Descripción de hallazgos: Árbol traqueo bronquial principal permeable. Disminución de volumen de ambos lóbulos superiores asociado a opacidad pleuro parenquimatosa en el ápice izquierdo, probablemente correspondientes a cambios cicatriciales. Nódulo pulmonar de 3 mm en el lóbulo inferior derecho. No observo masas pulmonares ni áreas de condensación. En el mediastino no hay evidente adenopatías. Corazón de tamaño normal. No hay alteraciones pericárdicas. No observo derrame pleural.
Impresión diagnóstica: Secuelas pulmonares parenquimatosas bi apicales. Pequeño nódulo pulmonar del lóbulo inferior derecho, de aspecto indeterminado.